Informe de TC de tórax

Hallazgos:
Tráquea y bronquios principales permeables. No se observan focos de condensación ni nódulos pulmonares. No se observa derrame pleural. Pericardio sin alteraciones. Corazón de tamaño normal. Grandes vasos mediastínicos permeables y de calibre conservado Reservorio de quimioterapia, con extremo distal del catéter en la unión cavo atrial. No se observan linfonodos mediastínicos mayores de 10 mm. Pequeño foco esclerótico en el cuerpo vertebral de D 10, sin cambios. No se observan lesiones óseas traumáticas ni destructivas.

Impresión:
Examen sin evidencias de diseminación torácica.